Descripción de hallazgos:
Vía aérea principal permeable. No se observa focos de condensación. Engrosamiento septal liso en el pulmón derecho, sin cambios significativos. El derrame pleural loculado derecho ha disminuido en la región posterosuperior, con un espesor actual de 9 mm (antes 22 mm). Persiste el lóculo de la región pleural anterolateral, actualmente con algunas imágenes densas en su espesor que pueden corresponder a contenido hemático. Asocia cambios de aspecto inflamatorio y enfisema de la pared torácica en relación al sitio de inserción y recorrido del tubo. El tubo pleural derecho se ha retirado parcialmente, ubicando su extremo distal en la región basal lateral derecha del espacio pleural. No se observa neumotórax significativo ni derrame pleural izquierdo. Leve derrame pericárdico, que no ha variado significativamente. La colección líquida paracardíaca derecha ha disminuido discretamente de tamaño, su mayor espesor que es de 7 mm. Tubos de drenaje mediastínicos sin cambios. En particular persiste la impronta y disminución de calibre de la vena braquiocefálica izquierda por la compresión del tubo de drenaje mediastínico de mayor calibre. Corazón y vasos del mediastino sin variaciones. Adenopatías mediastínicas pretraqueales e hiliares derechas, de hasta 10 mm. Las colecciones paratraqueal izquierda superior y pretiroidea han disminuido de tamaño. Catéter central derecho con extremo en vena cava superior. Resto sin cambios.

Impresión:
Derrame pleural derecho loculado que ha disminuido en su aspecto más posterior, persistiendo en región antero lateral. Disminución de tamaño de las colecciones mediastínica y cervicales. Resto del estudio sin cambios significativos.